TC de tórax
Hallazgos: Examen técnicamente adecuado, con buena opacificación de la arteria pulmonar y sus ramas. No se observan defectos de llene en el árbol arterial pulmonar compatibles con trombos. Tronco de la arteria pulmonar de 27 mm de diámetro. Cámaras cardiacas de tamaño conservado, con relación VD/VI < 1. Grandes vasos mediastínicos sin alteraciones. No se observan linfonodos mediastínicos aumentados de tamaño. Derrame pleural bilateral, de leve cuantía, mayor a derecha. Pericardio sin alteraciones. Árbol traqueo-bronquial principal permeable. Focos de condensación, asociado a atelectasias de los segmentos basales de ambos lóbulos inferiores. No se observan nódulos pulmonares sospechosos. Nódulos tiroideos bilaterales, el mayor de 10 mm a izquierda.
Impresión diagnóstica: Examen sin evidencias de tromboembolismo pulmonar. Focos de condensación con componente atelectásico de segmentos basales de los lóbulos inferiores. Derrame pleural bilateral, de leve cuantía.